TC de tórax
Descripción de hallazgos: Árbol traqueo-bronquial principal permeable con secreciones en sus paredes. Leve enfisema paraseptal. Lesiones cicatriciales en ambos lobulos superiores sin cambios. Nódulos pulmonares bilaterales conocidos, estables en tamaño. En ambos lobulos inferiores y particularmente a derecha, han aparecido densidades reticulares intralobulillares y vidrio esmerilado de distribución cortical, sin panal ni bronquiolectasias por tracción. Superficiales pleurales y pericardio sin alteraciones. Corazón de tamaño normal. Grandes vasos mediastínicos de trayecto y calibre normal. El tronco de la arteria pulmonar mide 23 mm, y la aorta ascendente mide 36 mm. No se observan linfonodos mediastínicos mayores a 10 mm. Esqueleto torácico sin lesiones destructivas.
Impresión diagnóstica: Lesiones cicatriciales y nodulos pulmonares sin cambios. Enfisema leve paraseptal. Signos de enfermedad intersticial pulmonar sin caracteres de especificidad ¿NSIP?